TC de tórax

Antecedente clínico: Tabaquismo Tráquea y bronquios principales permeables. Tenues densidades centrolobulillares distribuidas predominantemente en lóbulos superiores. No se observa nódulos pulmonares sospechosos. Estructuras vasculares mediastínicas de trayecto y calibre normales. Escasas placas calcificadas en las paredes aórticas. No se observa linfonodos mediastínicos aumentados de tamaño. Corazón de tamaño normal. Pericardio fino. Calcificaciones en arterias coronarias.

Impresión:
Densidades centrolobulillares compatibles con bronquiolitis respiratoria asociada a hábito tabáquico. Ateromatosis aórtica y coronaria.